DESCRIPCIÓN DE HALLAZGOS:
Árbol traqueo bronquial principal permeable. Opacidades con vidrio esmerilado, con algunas imágenes de ocupación del espacio aéreo que se asocia a escaso engrosamiento septal y áreas de respeto lobulillar; de distribución predominantemente periférica y peribroncovascular, mayor en ambas bases pulmonares. Sin panalización. Nódulo de 5 mm en cisural en segmento ápico posterior de lóbulo superior izquierdo. Superficies pleurales y pericardio sin alteraciones. Corazón de tamaño normal. Grandes vasos mediastínicos de trayecto normales. Aorta ascendente de 42 mm y tronco de la arteria pulmonar de 27 mm. Ateromatosis cálcica de las siguientes arterias: arco aórtico, aorta descendente, tronco braquiocefálico derecho, coronaria derecha y circunfleja. No se observan linfonodos mediastínicos aumentados de tamaño. Espondilosis dorsal.

IMPRESIÓN:
Enfermedad pulmonar difusa con aspecto de una Neumonía Organizada. Ateromatosis cálcica de la aorta y sus vasos.